INFORME DE TC DE TÓRAX
HALLAZGOS: Examen limitado por artefacto de movimiento. Adecuado contraste de arteria pulmonar y ramas principales. No se observa defecto de llene sugerentes de trombos. Tronco de la arteria pulmonar mide 25 mm. Corazón aumentado de tamaño, con crecimiento de cavidades derechas y una relación ventrículo derecho/ventrículo izquierdo mayor a 1. Aorta permeable y de calibre conservado, con extensas placas de ateroma de predominio hipodenso y superficie irregular, especialmente a nivel del cayado y de aorta abdominal sobre el nivel de las arterias renales. No se observa linfonodos mediastínicos aumentados de tamaño. Vía aérea central permeable. Leve engrosamiento septal bilateral y del intersticio peribroncovascular. Opacidades de aspecto atelectásico subsegmentario basal bilateral. Áreas de enfisema centrolobulillar en lóbulos superiores. Leve derrame pleural derecho y laminar a izquierda. Imágenes focales hepáticas hipodensas de aspecto quístico, la mayor de ellas en el segmento IV A de 19 mm. En las porciones visibles de ambos riñones se identifica algunas imágenes quísticas exofíticas, la mayor de 68 mm a izquierda.
IMPRESIÓN DIAGNÓSTICA: Examen sin evidencias de tromboembolismo pulmonar. Enfisema pulmonar. Cardiomegalia, con crecimiento de cavidades derechas. Engrosamiento bronquial que puede estar dado por edema intersticial. Leve derrame pleural bilateral. Ateromatosis aórtica extensa con placas de aspecto vulnerable. Quistes hepáticos y renales bilaterales.